Tomografía computada de tórax

Descripción de hallazgos:
Vía aérea central permeable. Opacidades en vidrio esmerilado parcheadas predominantemente periféricas que comprometen todos los lóbulos pulmonares, algunas con engrosamiento septal y aspecto de empedrado, asociadas a focos de condensación en el aspecto posterior de lóbulos inferiores, de mayor magnitud a derecha. No se observa nódulos sospechosos en parénquima evaluable. Superficies plurales sin alteraciones. Corazón de tamaño normal. Pericardio fino. Grandes vasos mediastínicos de trayecto y calibre normal. No se observa adenopatías mediastínicas. Disminución de la densidad hepática. Lesión exofítica en polo superior renal derecho de 24 mm. No se observa lesiones óseas de aspecto agresivo. Disminución de amplitud de un disco lumbar alto, con fractura de la plataforma superior de la vértebra inferior, parcialmente visualizado.

Impresión:
Hallazgos pulmonares altamente sugerentes de neumonía por COVID-19. Esteatosis hepática difusa. Lesión exofítica renal derecha, parcialmente caracterizable en este estudio no contrastado. Disminución de amplitud discal lumbar alta con fractura de la plataforma superior de la vértebra inferior, hallazgo parcialmente visible en este estudio.